Informe de TC de tórax

Hallazgos:
Engrosamiento parietal difuso de la aorta ascendente, arco aórtico y aorta descendente toracoabdominal, espontáneamente hiperdenso, que se extiende a los troncos supraaórticos proximales, los que se encuentran permeables. No se observa flap de disección aórtico. No se observa compromiso de la raíz aórtica. Pseudoaneurismas de reentrada en el origen del tronco arterial braquiocefálico, algunas arterias bronquiales inferiores y arterias frénicas. El de mayor tamaño corresponde al del tronco braquiocefálico, tiene una profundidad aproximada de 10 mm y una longitud de 34 mm. Placas de ateroma parcialmente calcificadas parietales aórticas. Origen del tronco celiaco, arteria mesentérica superior y arterias renales permeables. Corazón de tamaño conservado. Origen de las arterias coronarias normales, las que se encuentran permeables y sin imágenes sugerentes de placas significativas. Leve cantidad de líquido pericárdico espontáneamente hiperdenso. Tronco de la arteria pulmonar de calibre normal. Algunos linfonodos mediastínicos de hasta 10 mm. Vía aérea principal permeable. No se observan focos de condensación. Atelectasias subsegmentarias en los lóbulos inferiores. No se observa derrame pleural. Leve dilatación de la vía biliar intrahepática. Imágenes focales renales derechas hipodensas de aspecto quístico. Severa disminución de tamaño del riñón izquierdo, con marcado adelgazamiento del parénquima y dilatación pielocaliciaria.

Impresión:
Hallazgos compatibles con hematoma intramural aórtico tipo A, con compromiso de arco y aorta descendente toracoabdominal, de aspecto no reciente. Pseudoaneurismas de reentrada de ramas aórticas según lo descrito, el de mayor tamaño del tronco arterial braquiocefálico. Leve hemopericardio. Signos de nefropatía crónica izquierda.